TC de tórax

Hallazgos:
Árbol traqueobronquial principal permeable. Pulmones adecuadamente insuflados, no se observa foco de condensación. Imagen nodular de 3mm (imagen 200), de aspecto residual. No se observan nódulos pulmonares sospechosos. Superficies pleurales y pericárdica sin alteraciones. Corazón aumentado de tamaño a expensas de VI con adelgazamiento de la pared anteroseptal apical. El tronco de la arteria pulmonar mide 23 mm. Placas de gas en la pared aórtica y leve dilatación de la aorta descendente, no mayor de 30 mm. Ateromatosis aórtica. Linfonodo supraclavicular izquierdo de 7mm. No se observan linfonodos mediastínicos o hiliares aumentados de tamaño. Lesión hipodensa de cuerpo vertebral dorsal alto, de aspecto benigno. Fractura por aplastamiento con acuñamiento anterior de cuerpo vertebral dorsal bajo y lumbar. Nódulo tiroideo hipodenso izquierdo.

Impresión diagnóstica:
Linfonodo supraclavicular izquierdo levemente aumentado de tamaño. Fractura por aplastamiento de cuerpos vertebrales dorsales bajos y lumbares. Cicatriz de infarto al miocardio. Ateromatosis y leve dilatación de aorta descendente.